TC de tórax

Descripción de hallazgos:
Árbol traqueo-bronquial principal permeable. Engrosamiento de las paredes bronquiales bilateral, de predominio en los lóbulos superiores. Impactación mucosa de la vía aérea distal. Leve disminución de calibre del bronquio intermedio, sin variaciones. Cambios cicatriciales y algunas bronquiectasias en la región central del lóbulo superior derecho. Imágenes micronodulares bilaterales de distribución centrolobulillar, de predominio en los lóbulos superiores, sin cambios respecto estudio previo. Enfisema centrolobulillar bilateral. No se observa imágenes de condensación. Nódulos pulmonares bilaterales, el ubicado en lóbulo inferior izquierdo de 5 mm (imagen 145) sin cambios, el resto de los nódulos sin variación significativa de tamaño. No han aparecido nuevos nódulos. Superficies pleurales y pericardio sin alteraciones. Corazón de tamaño normal. Grandes vasos mediastínicos de trayecto y calibre normales. Placas de ateroma calcificadas en aorta torácica. Linfonodos mediastínicos de tamaño normal, algunos calcificados. Focos escleróticos en arcos costales izquierdos y vertebrales dorsales, el mayor en los elementos posteriores de T1, sin cambios respecto a examen previo. Secuelas de fracturas costales anteriores izquierdas. Tiroides heterogénea, con nódulos calcificados bilaterales.

Impresión:
Signos inflamatorios bronquiales bilaterales sin cambios significativos. Nódulos pulmonares bilaterales, estables en dos años.